Tomografía computada de tórax
Antecedentes: Neumonía grave. Síndrome distress respiratorio.
Hallazgos: Tubo traqueal bien situado. Tráquea y bronquios permeables. Leve enfisema. Persisten los focos de condensación en ambos lóbulos inferiores de similar extensión. En el lóbulo inferior derecho se observa una excavación de 16 mm. En el lóbulo inferior izquierdo dos pequeñas condensaciones nodulares se han excavado. Han disminuido levemente de tamaño los nódulos en el lóbulo superior izquierdo y persiste una condensación en el segmento anterior de 20 mm. En las distintas fases del examen no se observan diferencias en el reclutamiento alveolar. Leve derrame pleural bilateral sin signos de loculación. Aorta y arteria pulmonar de calibre conservado. Placas de calcio la pared aórtica y arterias coronarias. Corazón de tamaño normal. Vía venosa insinuada en la vena cava superior. Leve cantidad líquido pericárdico. No se observan adenopatías mediastínicas o hiliares. Estructura ósea sin lesiones destructivas o infiltrativas.
Impresión: Focos de condensación en los lóbulos inferiores de similar extensión y características que en el estudio anterior. Disminución leve de tamaño de los nódulos inflamatorios del lóbulo superior izquierdo. Foco de condensación en el lóbulo superior izquierdo sin cambios significativos. Leve derrame pleural bilateral.